Informe de TC de tórax
Hallazgos: Traquea y bronquios principales permeables. Engrosamiento de las paredes bronquiales y fenómenos de impactación mucosa bilaterales. Respecto a examen previo, han disminuido significativamente de tamaño el foco de condensación en el segmento anterior del lóbulo superior derecho y la imagen nodular descrita en la periferia del lóbulo medio, persistiendo algunas imágenes de relleno alveolar en los segmentos apical y posterior del lóbulo superior derecho. El derrame pleural derecho actualmente es de menor cuantía, asociándose a engrosamiento y realce tras la administración de medio de contraste de la pleura. No se observa derrame pleural a izquierda. También ha disminuido la atelectasia del lóbulo inferior derecho asociada al derrame. Nódulos centrolobulillares difusos bilaterales, la mayoría con distribución en árbol en brote, sin variaciones significativas. Grandes vasos mediastínicos de trayecto y calibre conservados, con placas de ateroma parietales parcialmente calcificadas aórticas y en troncos supraaórticos. Como variante, la arteria vertebral izquierda se origina en el arco aórtico. Corazón de tamaño conservado. Calcificaciones en arterias coronarias y en el anillo valvular mitral. No se observa derrame pericárdico. Linfonodos mediastínicos de menor tamaño que en examen previo, ninguno mayor de 10 mm. Linfonodos hiliares bilaterales de hasta 7 mm. Nódulo hipodenso tiroideo izquierdo de 7 mm.
Impresión: Condensación periférica del lóbulo superior derecho y opacidad nodular del lóbulo medio de significativo menor tamaño que en examen previo. Derrame pleural derecho loculado de moderada cuantía, asociado a atelectasia parcial del lóbulo inferior derecho y engrosamiento de las hojas pleurales. Signos de bronquiolitis infecciosa y de enfermedad de la vía aérea. Disminución de tamaño de adenopatías mediastínicas. Ateromatosis cálcica aórtica de troncos supra aórticos y de arterias coronarias.